Hallazgos: Examen técnicamente adecuado, con buena opacificación de la arteria pulmonar y sus ramas. No se observan imágenes sugerentes de trombos. Arterias hacia el lóbulo inferior derecho presentan alteraciones en su opacificación secundario a atelectasia. Tronco de la arteria pulmonar mide 32 mm de diámetro. Arterias segmentarias de diámetro aumentado y algunas tortuosas. Cardiomegalia a expensas de cámaras derechas, con reflujo del medio de contraste hacia venas supra hepáticas. La aurícula derecha mide 8 cm de diámetro mayor. Calcificación parchada parietal de la aurícula izquierda ¿ablación?. Calcificaciones en el plano de la válvula mitral. Linfonodos pre vasculares de tamaño normal. Derrame pleural bilateral, moderado a derecha y leve a izquierda, sin signos de tabicación. Atelectasia de lóbulos inferiores y lóbulo medio asociado al derrame. Tenues aéreas de atenuación en mosaico. Pequeños nódulos basales izquierdos de hasta 7 mm. Alambres de cerclaje esternal continuos. Electrodo de estimulación epicárdica abandonado. Esqueleto torácico sin lesiones traumáticas ni infiltrativas evidentes. Nódulo tiroideo izquierdo con extensión al mediastino superior de 2,5 x 1,6 cm. Signos de daño hepático crónico, asociado a ascitis y edema del tejido mesentérico y omento. Hernia supraumbilical. Edema superficial de la pared torácica.
Impresión: Cardiomegalia a expensas de cavidades derechas, asociado a signos de hipertensión pulmonar. Derrame pleural bilateral, mayor derecha. Atelectasia pasiva en los lóbulos inferiores y lóbulo medio. Pequeños nódulos pulmonares basales izquierdos de naturaleza indeterminada. Daño hepático crónico. Ascitis. Hernia de la pared abdominal.